TC de tórax

Antecedentes clínicos:
Cáncer de colon tratado. Se compara con examen de diciembre de 2015.

Descripción de hallazgos:
Vía aérea principal permeable. No se observa focos de condensación. Tenue vidrio esmerilado difuso bilateral y leve engrosamiento septal liso de predominio basal. Leve engrosamiento pleural apical bilateral y simétrico. Pequeños nódulos subpleurales en los lóbulos superiores que han permanecido estables. Otros pequeños nódulos sólidos de distribución aleatoria en lóbulo medio, lóbulo inferior derecho y lóbulo inferior izquierdo de hasta 4 mm, también estables. No han aparecido otros nódulos. No se observa derrame pleural. Grandes vasos mediastínicos permeables. El tronco arterial pulmonar mide 30 mm. Corazón levemente aumentado de tamaño. No se observa derrame pericárdico. No se identifica adenopatías mediastínicas. Esqueleto torácico sin lesiones destructivas.

Impresión diagnóstica:
Nódulos pulmonares bilaterales, estables. Tenue vidrio esmerilado y engrosamiento septal bilaterales, que pudieran traducir congestión pulmonar leve. Cardiomegalia leve.